TC de tórax
Hallazgos: Vía aérea central permeable. Artefactos de movimiento y examen en espiración que dificulta la interpretación. No se observan focos de condensación. Atelectasias subsegmentarias bibasales. No se observan nódulos sospechosos en el parénquima evaluable. Derrame pleural bilateral de moderada cuantía sin signos de loculación. Atelectasia pasiva adyacente. Defectos de llene completo asociado a aumento de calibre de las ramas segmentarias basales del LID compatible con trombos. Cardiomegalia global, de mayor severidad respecto estudio previo, con relación VD/VI = 1. Leve desviación del septo interauricular a derecha. No se observa derrame pericárdico. Calcificaciones de las arterias coronarias. Aumento de calibre del tronco de la arteria pulmonar, mide 35 mm, discretamente mayor que estudio previo. Restantes vasos mediastínicos de trayecto calibre habitual. Placas de ateroma parcialmente calcificadas en el arco aórtico y aorta descendente. Cambios postquirúrgicos de cirugía revascularización miocárdica. No se observan adenopatías mediastínicas, hiliares ni axilares. Catéter venoso yugular derecho con extremo distal que en vena cava superior. No se observa lesiones óseas destructivas. Alambres de cerclajes esternales continuos.
Impresión diagnóstica: No se observan hallazgos sospechosos de un compromiso infeccioso en el tórax. Tromboembolismo pulmonar en el lóbulo inferior derecho. Signos de hipertensión pulmonar y sobrecarga derecha. Cardiomegalia global. Moderado derrame pleural bilateral. Ateromatosis aortocoronaria.